HALLAZGOS:
Arbol traqueal y bronquios fuente permeables. Enfisema centro-lobulillar. Masa pulmonar lingular sólida de bordes mal delimitados, con un diámetro máximo en el plano axial de 58 mm. que infiltra bronquios segmentarios lingular y apicoposterior del lóbulo superior izquierdo asociado a atelectasia parcial hacia distal. Esta masa contacta el aspecto lateral izquierdo del corazón, sin un plano de clivaje evidente. Parénquima pulmonar con algunas áreas en mosaico, que se acentúan en espiración, sugerentes de atrapamiento aéreo. No se observa derrame pleural ni neumotórax. La aorta ascendente mide 40 mm. El tronco de la arteria pulmonar mide 25 mm. Linfonodos mediastínicos e hiliares izquierdos aumentados de tamaño. Corazón levemente aumentado de tamaño con crecimiento del ventriculo izquierdo y aumento de grosor de sus paredes. Extensas calcificaciones de plano valvular aortico. Placas de ateroma calcificadas en arco aórtico y troncos supraaórticos Pequeña hernia hiatal por deslizamiento. Fracturas costales izquierdas antiguas.

IMPRESIÓN:
Masa de aspecto neoplásico lingular con atelectasia distal. Linfonodos mediastínicos e hiliares izquierdos aumentados de tamaño. Enfisema pulmonar. Signos de valvulopatía aórtica. Dilatación e hipertrofia del ventrículo izquierdo Leve dilatación de la aorta ascendente. Ateromatosis cálcica aórtica.